TC de tórax
Descripción de hallazgos: Árbol traqueobronquial principal permeable. Leve progresión de los signos de fibrosis caracterizados panal de predominio subpleural y basal, retículo y bronquiolectasias y bronquiectasias por tracción. Han disminuido las áreas parcheadas de vidrio esmerilado y se han resuelto los focos de relleno alveolar del segmento superior del lóbulo inferior derecho, posterior del lóbulo superior derecho y en el segmento lateral del lóbulo medio. No se observa nódulos sospechosos ni derrame pleural. Corazón de tamaño aumentado. Persiste dilatación aneurismática del tercio apical del VI, no caracterizable en este estudio no contrastado. Ateromatosis extensa de las arterias coronarias. Persiste el aumento de diámetro del tronco de la arteria pulmonar, mide 39 mm. Ateromatosis calcificada de la aorta ascendente, descendente, arco aórtico, y de los vasos supra-aórticos. No es evaluable la placa ulcerada descrita previamente en este estudio no contrastado. Ha disminuido levemente tamaño los linfonodos mediastínicos. No se observan adenopatías. Esqueleto torácico sin lesiones traumáticas ni infiltrativas evidentes. Alambres de esternotomía continuos. Clips epicardios.
Impresión: Fibrosis pulmonar de patrón UIP conocida, con leve progresión de los signos de fibrosis. Disminución de densidad del vidrio esmerilado y resolución de las condensaciones descritas previamente. Signos de hipertensión pulmonar. Cardiomegalia. Aneurisma apical del VI, sin cambios. Ateromatosis aortocoronaria.